Descripción de hallazgos:
Vía aérea principal permeable. Dos focos de condensación nodulares rodeados de vidrio esmerilado en los segmentos posterior del lóbulo superior derecho y medial del lóbulo medio, periféricos, col leve extensión peribroncovascular. No se observa derrame pleural. Superficie pleural lisa. Grandes vasos del mediastino de calibre conservado, permeables, sin cambios inflamatorios adyacentes. Calcificaciones parietales aórticas. Corazón de tamaño normal, no se observa derrame pericárdico. Calcificación en arteria CD. Algunos linfonodos axilares y en el mediastino superior, no mayores de 10 mm. Aumento difuso de densidad del tejido adiposo subcutáneo de la pared torácica y leve engrosamiento el plano cutáneo. No se observa lesiones óseas traumáticas o destructivas torácica.

Impresión:
Condensaciones nodulares pulmonares derechas, de naturaleza indeterminada. Entre los diagnósticos diferenciales considerar infección, neumonía organizada y vasculitis. Indispensable controlar. Ateromatosis aortocoronaria. Signos de edema del tejido adiposo subcutáneo de la pared torácica.